Hallazgos:
Vía aérea principal permeable. Bronquiectasias quísticas y cilíndricas bilaterales, que predominan en regiones centrales de los lóbulos inferiores. Las paredes bronquiales se encuentran engrosadas y hay algunos fenómenos de impactación mucosa de la vía aérea periférica. Menor volumen del lóbulo inferior izquierdo. Opacidades nodulares centrolobulillares y en vidrio esmerilado peribroncovasculares, las que son más acentuadas en segmento posterior del lóbulo superior derecho y lóbulos inferiores, mayor a izquierda. No se identifican imágenes de condensación. Nódulos pulmonar en vidrio esmerilado de 5 mm en segmento apicoposterior del lóbulo superior izquierdo, paracisural. No se observa derrame pleural. Principales vasos mediastínicos de trayecto y calibre conservados. Calcificaciones de la pared aórtica. Linfonodos hiliares de hasta 8 mm a izquierda. Linfonodos mediastínicos de tamaño normal. Corazón de tamaño normal. Tiroides aumentada de tamaño, con densidad heterogénea. No se identifican lesiones esqueléticas significativas. Pequeña hernia diafragmática posterior derecha con contenido adiposo.

Impresión:
Bronquiectasias bilaterales. Tenues densidades nodulares centrolobulillares y en vidrio esmerilado bilaterales, que pudieran ser de origen inflamatorio. Pequeño nódulo en vidrio esmerilado en lóbulo superior izquierdo. Se sugiere controlar no antes de 6-8 semanas. Linfonodos hiliares aumentados de tamaño. Ateromatosis aórtica. Bocio difuso. Se sugiere estudiar en forma dirigida con ecografía.